Tomografía computada de tórax

Hallazgos:
Esófago torácico muestra contraste y contenido aéreo en su interior, leve engrosamiento difuso de la pared del esófago torácico, más acentuado en la unión cervicotorácica, aunque sin masas delimitadas. Corazón de tamaño normal, no observo adenopatías mediastínicas. Calcificación leve de aorta torácica y arterias coronarias. No observo derrame pericárdico. Superficies pleurales libres, sin derrame pleural. Pulmones poco insuflados, sin imagen de condensación. Atelectasia pasiva parcial del lóbulo inferior derecho. No observo alteración de la pleura, ni pericardio. Voluminosa hernia hiatal. No observo nódulos pulmonares. Escaso material lineal de alta densidad en trabéculas del VD y ramas segmentarias de arteria pulmonar.

Impresión:
Engrosamiento inespecífico del esófago torácico, mayor en la unión cervicotorácica, sin masas delimitadas. No observo nódulos pulmonares, ni adenopatías sospechosos de implantes torácicos a distancia.